DESCRIPCIÓN DE HALLAZGOS:
Árbol traqueo bronquial principal permeable. Grandes vasos mediastínicos de calibre y trayecto conservados. Focos de condensación ubicados en segmentos apicoposterior del LSI, segmento superior y segmento basal posterior del lóbulo inferior izquierdo, dos de ellos con áreas de cavitación, el más destacado en segmento superior del lobulo inferior izquierdo. Alrededor de este foco se observan nódulos pequeños de 6 mm aprox, de límites parcialmente definidos. El resto del parénquima pulmonar presenta en forma difusa un patrón micronodular de predominio centrolobulillar, mayor en los lóbulos superiores, que respeta la periferia de los campos pulmonares. No se observan signos de neumotórax ni derrame pleural. Presencia de numerosas adenopatías mediastínicos e hiliares izquierdas, algunos con centro necrótico y periferia captante, de ubicación paraaórticas izquierdas, ventana aortopulmonar, pretraqueales y subcarinales, de ellos hasta 13 mm de diámetro menor. Corazon de tamaño normal. Leve derrame pericáridico. Cálculo vesicular parcialmente calcificado.

IMPRESIÓN DIAGNÓSTICA:
Los hallazgos descritos son compatibles TBC pulmonar con diseminación endobronquial. Adenopatías mediastínicas secundarias. Leve derrame pericárdico. Colelitiasis.